Tomografía computada de tórax
Descripción de hallazgos: Elevación significativa del hemidiafragma izquierdo, no evidente en estudio previo. Tráquea y bronquios principales permeables. No se observa imágenes de condensación. Atelectasia parcial del lóbulo inferior izquierdo. Atelectasias subsegmentarias del lóbulo medio. Nódulos pulmonares bilaterales, los mayores de hasta 6 mm. en el lóbulo inferior, que no han variado significativamente respecto a examen previo. No se observa derrame pleural ni neumotórax. Aorta permeable y de calibre conservado. Tronco de la arteria pulmonar de calibre normal. No se visualiza las venas yugular interna ni el tronco venoso braquio cefálico a izquierda. Cámaras cardiacas de tamaño normal. Calcificaciones en el plano valvular aórtico. No se observa linfonodos mediastínicos mayores de 10 mm. Nódulo heterogéneo tiroídeo izquierdo de 28 mm.
Impresión: Signos de parálisis diagragmática izquierda, Atelectasia parcial del lóbulo inferior izquierdo. Nódulos pulmonares bilaterales sugerentes de implantes secundarios sin variaciones significativas respecto a examen previo. Nódulo tiroídeo izquierdo.